TC DE TÓRAX
HALLAZGOS: Enfermedad pulmonar difusa caracterizada por aumento de la densidad del parénquima pulmonar con patrón de atenuación en vidrio esmerilado y zonas de retículo intralobulillar, asociadas en algunas zonas a bronquiolectasias por tracción lo que sugiere fibrosis. El compromiso es bilateral y tiene distribución periférica y peribroncovascular. No se aprecia un predominio en el eje cráneo caudal, destacando sin embargo que las zonas de mayor fibrosis se ubican en el lóbulo superior derecho y lóbulo medio, con respeto relativo de los lóbulos inferiores. No se observa panalización como elemento predominante. Se observa algunas imágenes aisladas de lobulillos de mayor transparencia. No se observa formaciones quísticas intrapulmonares. No se observa foco de condensación. El árbol tráqueo bronquial principal se observa permeable. En mediastino se observan linfonodos discretamente aumentados de tamaño. Cámaras cardíacas de tamaño dentro de rangos normales. El tronco de la arteria pulmonar se observa discretamente dilatado (3.2 cm. aproximadamente ). Placas calcificadas en las paredes aórticas.
IMPRESIÓN: Enfermedad pulmonar difusa con elementos de fibrosis sin un patrón característico de UIP. Por la distribución de la fibrosis considerar entre los diagnósticos diferenciales una alveolitis extrínseca.